TC de tórax
Hallazgos: Árbol bronquial derecho permeable. Carina, bronquio principal y bronquios lobares izquierdos ocupados por secreciones, asociado a hipoinsuflación del pulmón de este lado. A izquierda se observa un patrón en vidrio esmerilado que ocupa gran parte del lóbulo superior y los segmentos basales del lóbulo inferior, que podrían estar en contexto de un cuadro inflamatorio infeccioso o estar dado por hipoinsuflación. No se observan focos de condensación ni nódulos de aspecto sospechoso. Fino patrón reticular periférico asociado a vidrio esmerilado posterior en ambas bases pulmonares, de aspecto hipoventilatorio. Corazón aumentado de tamaño. Aorta torácica de calibre normal. Tronco de la arteria pulmonar dilatado hasta 31mm y dilatación de las ramas arteriales principales. No se observa derrame pleural ni pericárdico. No se identifican linfonodos mediastínicos aumentados de tamaño. Tubo orotraqueal a 38mm de la carina.
Impresión: Importante contenido de secreciones en el bronquio principal y segmentario izquierdo. Considerar origen aspirativo. Patrón en vidrio esmerilado que ocupa gran parte del pulmón izquierdo, que podría estar en contexto de un cuadro inflamatorio infeccioso o hipoinsuflación. Cardiomegalia. Leve aumento de calibre de la arteria pulmonar.